TC de tórax

Hallazgos:
Árbol traqueo-bronquial principal permeable. Pulmones adecuadamente insuflados, sin imágenes de condensación ni nódulos. Bula lingular de 2 cm. Líneas atelectásicas basales bilaterales. Superficies pleurales y pericardio sin alteraciones. Corazón de tamaño normal. Grandes vasos mediastínicos de trayecto y calibre normales. No se observan linfonodos mediastínicos aumentados de tamaño. Fractura de la unión costoesternal de la 1° costilla derecha, no desplazada.

Impresión:
Fractura de la unión costoesternal de la 1° costilla derecha, no desplazada.